Tomografía computada de tórax

Descripción de hallazgos:
Árbol traqueo-bronquial principal permeable. Alteración pulmonar difusa , con aumento de atenuación en vidrio esmerilado, con áreas de retículo, quistes, bronquiectasias y bronquiolectasias por tracción mayor hacia las bases. Existe fina banda de respeto subpleural. No se observa panalización. Pequeños nódulos pulmonares de 3 y 4 mm en segmento apical del LSD (IMG 51) y segmento lateral del LII (IMG96), de aspecto indeterminado. Superficies pleurales y pericardio sin alteraciones. Corazón de tamaño normal. Grandes vasos mediastínicos de trayecto y calibre normales. Algunas placas ateromatosas calcificadas en el arco aórtico y coronarias. No se observan linfonodos mediastínicos aumentados de tamaño, miden hasta 8 mm. Cambios degenerativos multisegmentarios en columna dorsal.

Impresión diagnóstica:
Enfermedad pulmonar difusa con elementos de fibrosis, y patrón sugerente de NSIP. Pequeños nódulos pulmonares, de aspecto indeterminado. Ateromatosis cálcica aórtica y coronaria.